Informe de TC de tórax

Antecedentes clínicos:
Derrame pleural en estudio.

Descripción de hallazgos:
Estudio limitado por artefactos de movimiento de hipoinsuflación. Neumotórax y leve cantidad de derrame pleural derechos, con tubo de pleural en región postero lateral del campo pulmonar, en relación a la cisura menor. Pequeño neumotórax anterior izquierdo y bullas enfisematosas. Enfisema pulmonar centroacinar y paraseptal y moderado. Opacidades de relleno alveolar y condensación en ambas bases pulmonares y en lóbulo medio, asociada a algunas densidades en vidrio esmerilado y engrosamiento bronquial. También se aprecia engrosamiento septal, con cierta distribución peribronquial. Algunos nódulos mal definidos de hasta 8 mm visibles en lóbulo superior derecho (imágenes 97 y 124). Bandas parenquimatosas atelectásicas bilaterales. Dilatación de la aorta torácica con un calibres máximos de 42 y 36 mm en aorta ascendente y descendente proximal respectivamente. Ateromatosis mixta, con gran placa hipodensa en el arco aórtico. Troncos supraaórticos de configuración habitual y tortuosos. Corazón de tamaño conservado. Calcificaciones en vasos coronarios. Tronco de la arteria pulmonar pulmonar, mide 32 mm. No identifico adenopatías mediastínicas. Imágenes de aspecto quístico visualizada parcialmente en hemiabdomen izquierdo y que muestra calcificación de su pared. Quiste renal derecho. Fracturas con aplastamiento de cuerpos vertebrales lumbares altos.

Impresión diagnóstica:
Leve hidroneumotórax derecho, con drenaje pleural. Leve neumotórax anterior izquierdo. Opacidades de relleno alveolar y focos de condensación de aspecto inflamatorio infeccioso. Se sugiere controlar una vez resuelto el cuadro agudo. Nódulos pulmonares de naturaleza indeterminada. Enfisema pulmonar, con presencia de bullas. Dilatación del tronco la arteria pulmonar, que puede traducir hipertensión pulmonar. Ateromatosis aórtica, de vasos coronarios y troncos supraaórticos.